TC de tórax

Hallazgos:
Vía aérea principal permeable. No se observa focos de condensación. Persiste el nódulo en vidrio esmerilado del segmento ápico posterior del lóbulo superior izquierdo y el nódulo de 3 mm del segmento medial del lóbulo medio, sin variaciones de tamaño. No han aparecido nuevos nódulos. No se observa derrame pleural. Grandes vasos mediastínicos de calibre y trayecto normales. Corazón de tamaño normal. Linfonodos mediastínicos de tamaño normal. Algunos linfonodos supra claviculares bilaterales de hasta 6 mm, sin variaciones. Esqueleto torácico sin lesiones destructivas.

Impresión diagnóstica:
Nódulos pulmonares estables en tamaño. Examen sin cambios respecto a estudio previo.